Descripción de hallazgos:
Árbol traqueobronquial principal permeable. Leves dilataciones bronquiales cilíndricas bibasales. Banda atelectásica basal derecha. Pneumatocele basal izquierdo de 17mm. Parénquima pulmonar sin imágenes de condensación ni nódulos sospechosos. Nódulo en vidrio esmerilado puro de 7 mm en el segmento posterior del LSD (Imagen 119), sin cambios de tamaño ni morfología respecto a estudio previo. Superficies pleurales y pericardio sin alteraciones. Corazón de tamaño normal. Grandes vasos mediastínicos de trayecto y calibre normales. Como variante anatómica se identifica vena vertical que conecta a la vena subclavia izquierda con el seno coronario (vena de Marshall). No se observa linfonodos mediastínicos aumentados de tamaño. No se aprecia lesiones óseas traumáticas ni destructivas.

Impresión:
Nódulo pulmonar subsólido estable. Se siguiere controlar (p.ej. con tomografía no contrastada en 1 año). Leve dilataciones bronquiectásicas bibasales.